Hallazgos:
Tráquea y bronquios principales permeables. Parénquima pulmonar insuflado, presentando enfisema leve, y atenuación no homogénea con áreas de menor atenuación en las bases, que al adquirir en espiración muestran atrapamiento aéreo. Atelectasias organizadas subsegmentarias del lóbulo medio y la língula. Bandas pleuroparenquimatosas apicales, de aspecto residual. No se demostró foco de condensación. Corazón y grandes vasos del mediastino de calibre y trayecto normal, no se demostró adenopatías mediastínicas. Superficies pleurales, pericardio sin alteraciones. En la las imágenes incluidas de la región cervical inferior se ve un nódulo paraesofágico izquierdo, bien delimitado de aproximadamente 15 mm, (imagen 21). No se demostró lesiones óseas destructivas.

Impresión:
Pequeña lesión nodular paraesofágica cervical, se sugiere caracterizar con estudio dirigido (tomografía cervical contrastada). Leve enfisema y alteración de la vía aérea de conducción de predominio basal, en espectro de patologías asociadas a la exposición al humo de tabaco.